Tomografía computada de tórax

Hallazgos:
Árbol tráqueo bronquial principal permeable. Atelectasias parcial de los lóbulos inferiores. Atelectasias subsegmentarias lingulares. No se observa foco de condensación. No se observa nódulos mayores de 4 mm en la porción valorable del parénquima pulmonar. Derrame pleural bilateral, moderado a derecha y leve a izquierda. No se observa signos de loculación. Corazón de tamaño normal. Ateromatosis coronaria. Grandes vasos mediastínicos de calibre y trayecto conservado. Ateromatosis calcificada aórtica y de vasos supraaórticos. No se observa linfonodos mediastínicos mayores de 10 mm de diámetro menor. Catéter yugular derecho, con su extremo distal hacia la vena subclavia derecha. Esqueleto sin lesiones traumáticas ni destructivas evidentes. Signos de edema del tejido adiposo subcutáneo de la pared torácica.

Impresión diagnóstica:
Derrame pleural bilateral, con atelectasia de lóbulos inferiores y língula. Ateromatosis aortocoronaria y de vasos supraaórticos. Catéter venoso yugular derecho con su extremo distal en la vena subclavia derecha.